Tomografía computada de tórax

Descripción de hallazgos:
Vía aérea principal permeable, con discreto engrosamiento parietal bronquial. Foco de vidrio esmerilado en el segmento apical del lóbulo superior derecho. Bandas pleuroparenquimatosas apicales bilaterales no calcificadas asociadas a leve dilatación bronquiolar, posiblemente secuelares. Engrosamiento pleural derecho con calcificaciones gruesas, alcanzado en la región basal aproximadamente 22 mm de espesor, se acompaña de disminución de volumen del pulmón ipsilateral, con atelectasias en banda periféricas y atelectasia redonda en el lóbulo inferior. Patrón de atenuación en mosaico en el pulmón izquierdo, con disminución del número estructuras vasculares en las áreas de menor densidad. No se observa derrame ni engrosamiento pleural izquierdo. Pequeña hernia de parénquima pulmonar en el segundo espacio intercostal anterior derecho. Grandes vasos mediastínicos permeables y de calibre normal. Corazón de tamaño normal. No se observa derrame pericárdico. No se observa adenopatías mediastínicas ni hiliares. Secuelas de fracturas costales derechas. No se observa lesiones óseas destructivas. Pequeño cálculo calcificado en el lumen vesicular. Quistes renales derechos de aspecto simple.

Impresión:
Signos de toracoplastia a derecha. Engrosamiento pleural secuelar a derecha. Foco de vidrio esmerilado y del lóbulo superior derecho, que puede ser de origen inflamatorio. Signos de bronquiolitis constrictiva del pulmón izquierdo. Colelitiasis.